TC de tórax
Descripción de hallazgos: Árbol traqueo-bronquial principal permeable. Se observa en ambos pulmones imágenes reticulares intralobulillares, asociadas a panalización de predominio periférico y con un gradiente apico-basal, en forma bilateral y simétrica. También se observan bronquiectasias y bronquioloectasias por tracción mas acentuadas a nivel de las bases. No se observan condensaciones ni nódulos mayores a 4 mm. Superficies pleurales y pericardio sin alteraciones. Corazón de tamaño normal. Grandes vasos mediastínicos de trayecto y calibre normales. No se observan linfonodos mediastínicos aumentados de tamaño. Esqueleto torácico sin lesiones. Pequeño nódulo tiroideo calcificado izquierdo, de 5 mm. Incidentalmente se observa hernia hiatal por deslizamiento. Imágenes calcificadas retroperitoneales, de hasta 16 mm, que pueden corresponder a linfonodos calcificados.
Impresión diagnóstica: Enfermedad pulmonar difusa fibrótica, con patrón consistente con UIP. Hernia hiatal por deslizamiento.